Hallazgos:
Examen técnicamente adecuado, con buena opacificación de la arteria pulmonar y sus ramas. No se observan defectos de llene en el árbol arterial pulmonar compatibles con trombos. Tronco de la arteria pulmonar de 31 mm de diámetro. Cámaras cardiacas de tamaño conservado, con relación VD/VI < 1. Grandes vasos mediastínicos sin alteraciones. No observo signos de TVP en la venografía. No se observan linfonodos mediastínicos aumentados de tamaño. Superficies pleurales y pericardio sin alteraciones. Árbol traqueo-bronquial principal permeable. Múltiples focos en vidrio esmerilado extensos en todos los lóbulos pulmonares, de ubicación predominantemente periférica, con algunas áreas de relleno alveolar. Bandas parenquimatosas en el lóbulo superior izquierdo y en ambos lóbulos inferiores. Leve derrame pleural bilateral. Esqueleto torácico sin lesiones. Leves cambios degenerativos de columna dorsal.

Impresión:
Examen sin evidencias de tromboembolismo pulmonar. Hallazgos descritos en parénquima pulmonar son altamente sugerentes de neumonía por covid-19. Derrame pleural leve bilateral. Dilatación del tronco de la arteria pulmonar.